Tomografía computada de tórax
Descripción de hallazgos: Árbol traqueo bronquial principal permeable. No se observa imágenes de condensación. Tenue nódulo en vidrio esmerilado en el segmento apical del lóbulo superior derecho, de 5 mm (imagen 70, serie 1). Pequeño nódulo de 4 mm en el segmento apicoposterior de lóbulo superior izquierdo (imagen 91). No se observa derrame pleural. Pericardio sin alteraciones. Corazón de tamaño normal. Grandes vasos mediastinicos de trayecto y calibre conservados. No se observa linfonodos mediastínicos mayores a 10 mm. Esqueleto torácico sin lesiones traumáticas ni infiltrativas evidentes.
Impresión: Nódulo en vidrio esmerilado pulmonar apical derecho, de naturaleza indeterminada. Controlar en 3 meses.